Hallazgos: Árbol traqueo bronquial principal permeable. No se identifican imágenes de condensación ni nódulos. Algunas atelectasias subsegmentarias bibasales y del lóbulo medio. No se observa neumotórax. No se identifica derrame pleural ni pericárdico. No se identifican linfondos mediastínicos aumentados de tamaño. No se observan lesiones óseas traumáticas ni destructivas. Calcificación del ligamento longitudinal anterior de la columna dorsal. Como hallazgo incidental se identifica una lesión quística de 90 mm en el polo superior del riñón derecho.
Impresión: Bandas atelectásicas bibasales.